TC de tórax

Hallazgos:
Árbol tráqueo-bronquial principal permeable. Tubo endotraqueal a 4 cm de la carina. Grandes vasos mediastínicos de trayecto y calibre normal. Neumotórax izquierdo de moderada cuantía, asociado a la presencia de enfisema subcutáneo que se extiende desde el tórax a cuello y al abdomen afectando principalmente la cara anterior. Tubo de drenaje ingresando por lateral a medial izquierdo, el cual impresiona en espacio pleural. Condensaciones bibasales de ambos lóbulos inferiores ya descrita en examen previo, salvo que ahora han aumentado, comprometiendo todo el lóbulo inferior derecho y lóbulo medio. A izquierda el lóbulo inferior y parte del superior. A ambos lados las condensaciones presentan áreas hipodensas, con algunas cavitaciones compatible con neumonia necrotizante. Leve a moderado derrame a derecha. No se observa linfonodos mediastínicos aumentados de tamaño. Corazón de tamaño normal. Esófago con sonda avanzada al abdomen.

Impresión:
Extenso componente condensante, el cual ha aumentado en cuantía y con aspecto de neumonia multifocal necrotizante. Leve a moderado derrame pleural derecho loculado. Moderado neumotórax izquierdo. Importante enfisema subcutáneo.